TC de tórax

Hallazgos:
Árbol tráqueo-bronquial principal permeable. Grandes vasos mediastínicos de trayecto y calibre normal. Aorta ascendente mide 29 mm, pulmonar mide 22 mm y aorta descendente mide 21mm. Pulmones insuflados, existe ascenso diafragmático izquierdo e imagen de atelectasia subsegmentaria del lóbulo medio. Múltiples nódulos pulmonares distribuidos al azar, irregulares, de diferentes tamaños, comprometiendo todos los lóbulos pulmonares, el mayor de 19 mm en segmento lingular inferior izquierdo contactando ampliamente el diafragma. No se observa derrame pleural. Engrosamiento con densidad de partes blandas prevascular que debe corresponder a adenopatia, de 23 mm Corazón de tamaño normal. No se observan lesiones de esqueleto torácico.

Impresión:
Múltiples nódulos pulmonares compatibles con implantes secundarios. Adenopatía mediastínica.